Hallazgos: Via aerea superior y bronquios principales permeables. Calibre conservado. Corazón de configuración normal. No se observa derrame pericardico. No se visualizan adenopatias mediastinicas. Aisladas calcificaciones en arterias coronarias. Ateromatosis cálcica de la aorta. No se observan focos de condensación, nódulos ni masas de carácter sospechoso. No se evidencia derrame pleural.
Impresión: Ateromatosis aortica y coronaria.